Tomografía computada de tórax
Hallazgos: Examen con adecuada opacificación del tronco de la arteria pulmonar y sus ramas, sin identificarse defectos de llene compatibles con trombos. Tronco de la arteria pulmonar de 25 mm de diámetro. Aorta y vasos arteriales supraaórticos de calibre normal, con ateromatosis. Corazón de tamaño normal, sin signos de sobrecarga del ventrículo derecho. Ateromatosis coronaria. No se observa derrame pleural ni pericárdico. Placas pleurales calcificadas bilaterales en el aspecto costal y en pleura diafragmática izquierda. No se identifican linfonodos mayores de 10 mm. Vía aérea principal permeable. Focos de vidrio esmerilado y pequeños focos de condensación bilaterales, algunos de morfología redondeada, de distribución periférica y peribroncovascular, que comprometen todos los lóbulos pulmonares, con predominio en las regiones basales. Quiste aéreo de 11 mm en el segmento basal posterior del lóbulo inferior izquierdo. No se observan lesiones óseas de aspecto agresivo. Pequeña hernia hiatal. Lesiones quísticas renales bilaterales de hasta 18 mm a izquierda. Divertículos colónicos no complicados.
Impresión: Examen sin evidencia de tromboembolismo pulmonar Neumonía multifocal, con patrón altamente sugerente de COVID-19. Placas pleurales bilaterales, sugerentes de enfermedad pleural asociada a asbesto. Ateromatosis aortocoronaria y de vasos supraaórticos. Pequeña hernia hiatal.